TC DE TÓRAX
DESCRIPCIÓN DE HALLAZGOS: Artefacto por movimiento respiratorio. Vía aérea principal permeable. No se observa condensaciones ni nódulos pulmonares. Tampoco derrame pleural. Grandes vasos mediastínicos de calibre conservado. Placas de ateroma parcialmente calcificadas parietales en la aorta. Corazón de tamaño normal, no se observa derrame pericárdico. Pequeña hernia hiatal por deslizamiento. No se observaron adenopatías ni lesiones óseas de carácter agresivo. Pequeños nódulos hipodensos tiroideos.
IMPRESIÓN DIAGNÓSTICA: Sin evidencia de diseminación torácica. Hernia hiatal. Nódulos tiroideos. Ateromatosis aórtica.